Tomografía computada de tórax

Hallazgos:
Árbol traqueo-bronquial principal permeable. Bronquiectasias cilíndricas en el segmento apical del lóbulo superior derecho, lóbulo medio y lóbulos inferiores, mayor a derecha. Leve enfisema centrolobulillar. No se observa focos de condensación. Nódulos menores de 3 mm en el lóbulo medio (imagen 154 ), en la língula ( imagen 166), en el segmento superior del lóbulo inferior derecho ( imagen 172 ) y en el segmento basal posterior del lóbulo inferior izquierdo ( imagen 301), posiblemente corresponda a fenómenos de impactación mucosa. No se observa nódulos sospechosos. Nódulos triangulares de base pleural menor de 3mm (imagen 166 y 183), que pueden corresponder a linfonodos. Superficies pleurales y pericardio sin alteraciones. Corazón de tamaño normal. Ateromatosis de arterias coronarias, calcificaciones en anillo válvula mitral. No se identifica linfonodos mayores a 10 mm en este estudio sin contraste. Grandes vasos mediastínicos de calibre normal. Ateromatosis cálcica aortica y de vasos superoaorticos. Esqueleto torácico sin alteraciones significativas.

Impresión:
Bronquiestasias bilaterales. Leve enfisema centrolobulillar. Ateromatosis cálcica aortica, coronaria y vasos supraaórticos.